Informe de TC de tórax
Descripción de hallazgos: Vía aérea principal permeable. No se observa focos de condensación. Bandas atelectásicas bibasales. Los nódulos pulmonares sólidos bilaterales de distribución aleatoria que se controlan permanecen estables en número y tamaño. Se ha resuelto el vidrio esmerilado y el engrosamiento septal descritos en examen previo. No se observa derrame pleural. Grandes vasos mediastínicos permeables y de calibre normal. Cámaras cardíacas de tamaño normal. Aumento de grosor de las paredes del VI. Calcificación del anillo mitral. Linfonodos mediastínicos de tamaño normal. Reservorio en región pectoral derecha con catéter con extremo distal insinuado en aurícula derecha. Esqueleto torácico sin lesiones infiltrativas.
Impresión diagnóstica: Nódulos pulmonares bilaterales compatibles con implantes secundarios, estables. Ateromatosis aórtica. Hipertrofia ventricular izquierda.